Descripción de hallazgos: Vía aérea principal permeable. Tenues opacidades reticulares en vidrio esmerilado subpleurales en el aspecto posterior de ambos campos pulmonares, que impresionan de aspecto hipoventilatorio. Atelectasias subsegmentarias bibasales. Nódulos sólidos de 3 y 4 mm en el segmento basal lateral del lóbulo inferior derecho, de aspecto indeterminado (imágenes 232 y 238, respectivamente). No se identifican focos de condensación. Superficies pleurales y pericardio sin alteraciones. Corazón de tamaño normal. Grandes vasos mediastínicos de calibre conservado. No se observan linfonodos mediastínicos aumentados de tamaño.
Impresión: Nódulos pulmonares derechos, de aspecto indeterminado. Atelectasias subsegmentarias bibasales.